Informe de TC de tórax
Hallazgos: Arbol tráqueo bronquial principal permeable. Pulmones adecuadamente insuflados, no se observan imágenes de condensación. Nódulos pulmonares bilaterales menores a 5 mm sin cambios respecto a examen previo. Superficies pleurales y pericardio sin alteraciones. Corazón de tamaño normal. Grandes vasos mediastínicos de trayecto y calibre normal. No se observa linfonodos mediastínicos aumentados de tamaño. Esqueleto torácico sin alteraciones patológicas significativas.
Impresión: Pequeños nódulos pulmonares de naturaleza indeterminada, sin cambios respecto a examen previo.